Informe de TC de tórax
Hallazgos: Examen técnicamente adecuado, con buena opacificación de la arteria pulmonar y sus ramas. No se observan defectos de llene en el árbol arterial pulmonar compatibles con trombos. Tronco de la arteria pulmonar de 21 mm de diámetro. Cámaras cardiacas de tamaño conservado, con relación VD/VI < 1. Grandes vasos mediastínicos sin alteraciones. No se observan linfonodos mediastínicos aumentados de tamaño. Leve derrame pleural bilateral. Pericardio sin alteraciones. Árbol traqueo-bronquial principal permeable. Atelectasia lineal basal derecha. No se observan imágenes de condensación ni nódulos. Acuñamiento anterior del cuerpo vertebral D10 y disminución de altura de D12 2 nódulos tiroideos derechos de 8 y 15 mm de diámetro.
Impresión: Examen sin evidencias de tromboembolismo pulmonar. Atelectasia lineal basal derecha. Leve derrame pleural bilateral. Fractura por aplastamiento de D10 y disminución de altura de D12. Nódulos tiroideos derechos.